TOMOGRAFÍA COMPUTADA DE TÓRAX

HALLAZGOS:
Examen técnicamente adecuado, con buena opacificación de la arteria pulmonar y sus ramas. No se observan defectos de llene en el árbol arterial pulmonar compatibles con trombos. Tronco de la arteria pulmonar de 20 mm de diámetro. Cámaras cardiacas de tamaño conservado, con relación VD/VI < 1. No se observa derrame pericárdico. Grandes vasos mediastínicos sin alteraciones. Ateromatosis aórtica. Adenopatías paratraqueales izquierdas, periesofágicas y subcarinales de hasta 12 mm. Prótesis esofágica en tercio superior y medio. Árbol traqueo-bronquial principal permeable. Múltiples nódulos sólidos y cavitados de distribución azarosa ubicada en todos los lóbulos pulmonares, miden entre 4 y 16 mm. No se identifican imágenes de condensación ni derrame pleural. Cambios degenerativos de columna dorsal.

IMPRESIÓN DIAGNÓSTICA:
Examen sin evidencias de tromboembolismo pulmonar. Múltiples nódulos pulmonares de aspecto metastásico. Adenopatías mediastínicas. Ateromatosis aórtica.